Hallazgos:
Examen técnicamente adecuado, con buena opacificación de la arteria pulmonar, la aorta, y sus ramas. No se observan defectos de llene endovasculares en el árbol arterial pulmonar compatibles con trombos. Tronco de la arteria pulmonar de 28 mm de diámetro. Relación VD/VI < 1. Grandes vasos mediastínicos sin alteraciones. No se observan calcificaciones de arterias coronarias. Aorta torácica y abdominal de calibre normal, permeable en toda su extensión. Escasas placas de ateroma calcificado en la pared de la aorta a nivel del arco. No se observan linfonodos mediastínicos aumentados de tamaño. Corazón de tamaño normal. Superficies pleurales y pericardio sin alteraciones. Árbol traqueo-bronquial principal permeable. No se observa focos de condensación ni nódulos. Opacidades en vidrio esmerilado en la periferia de ambos lóbulos inferiores que puede estar en contexto de hipoinsuflación. Esqueleto torácico sin lesiones.

Impresión:
Examen sin evidencias de tromboembolismo pulmonar. Leve ateromatosis aórtica.